TC de tórax

Hallazgos:
Árbol traqueo-bronquial principal permeable. Moderado enfisema centrolobulillar y leve enfisema paraseptal, que no ha variado significativamente. Persisten tenues opacidades centrolobulillares en vidrio esmerilado, con aspecto de bronquiolitis respiratoria. Bandas atelectásicas bibasales. Discreto aumento de tamaño de dos opacidades nodulares poligonales pulmonares en el segmento posterior de lóbulo superior derecho, mide 6 mm (imagen 177) y previamente 5 mm (en estudio volumétrico semi automático presenta un volumen de 0,081 ml y que no ha variado significativamente) y de otro en el segmento basal lateral del lóbulo inferior derecho mide 5 mm (imagen 297) y previamente 4 mm (en estudio volumétrico semi automático presenta un volumen de 0,053 ml y antes 0,023 ml). El resto de los nódulos no muestra cambios significativos de tamaño. Tampoco han aparecido nuevos nódulos. Imagen quística de paredes algo engrosadas en segmento en lóbulo superior derecho (imagen 121), que no hay cambios significativos de tamaño. No se identifican focos de condensación. Superficies pleurales y pericardio sin alteraciones. Corazón de tamaño normal. Calcificaciones en plano valvular aórtico. Ectasia de la aorta ascendente, mide hasta 44 mm. Resto de los grandes vasos mediastínicos de trayecto y calibre normales. Ateromatosis aórtica y de troncos supraaórticos. No se observan linfonodos mediastínicos aumentados de tamaño. Esqueleto torácico sin lesiones traumáticas ni infiltrativas evidentes. Reservorio quimioterapia región pectoral derecha, con extremo distal del catéter en vena cava superior.

Impresión:
Mínimo incremento de tamaño de dos pequeños opacidades nodulares pulmonares derechas, de naturaleza indeterminada. Por su morfología pueden corresponder a linfonodos intrapulmonares. Resto de los nódulos pulmonares estables. Enfisema pulmonar. Signos de bronquiolitis respiratoria, sin cambios. Ateromatosis aortica y de vasos supraaórticos. Dilatación de la aorta ascendente de la aorta ascendente.